Tomografía computada de tórax
Hallazgos: Vía aérea central permeable. No se observan focos de condensación. Engrosamiento las paredes de los bronquios segmentarios y subsegmentarios del lóbulo inferior derecho, asociado a tenues opacidades nodulares centrolobulillares en la periferia del segmento basal posterior, lateral y anterior del lóbulo inferior derecho. Bandas atelectásicas bibasales, mayor a derecha. No se observan nódulos sospechosos. Superficies pleurales sin alteraciones. Corazón de tamaño normal. Calcificaciones de las arterias coronarias. No se observa derrame pericárdico. Grandes vasos mediastínicos de trayecto calibre habitual. Placas de ateroma parcialmente calcificadas en arco, aorta descendente y ambas arterias carótidas comunes. No se observan adenopatías mediastínicas, hiliares ni axilares. Pequeña hernia hiatal por deslizamiento. No se observa lesiones óseas destructivas.
Impresión: Signos de bronquiolitis infecciosa en el lóbulo inferior derecho. Ateromatosis aortocoronaria.